Tomografía computada de tórax
Hallazgos: Tráquea y bronquios permeables, de calibre conservado. Parénquima pulmonar de estructura normal, sin focos de condensación. Granuloma calcificado en el lóbulo superior izquierdo. No se observa derrame pleural. Grandes vasos mediastínicos de trayecto y calibre normal. Corazón de tamaño normal. Pericardio sin alteraciones. Linfonodos hiliares y mediastínicos de tamaño normal. No se observan lesiones óseas.
Impresión: Examen sin hallazgos sugerentes de diseminación secundaria en el tórax.